TOMOGRAFÍA COMPUTADA DE TÓRAX

HALLAZGOS:
Tráquea y bronquios principales permeables. No se identifican imágenes de condensación. Pequeño nódulo subpleural de 4 mm en el segmento basal posterior del lóbulo inferior izquierdo, sin cambios significativos de tamaño. También se identifica otro pequeño nódulo subpleural de 5 mm en el segmento medial del lóbulo medio ((imagen 225), sin cambios significativos de tamaño respecto al estudio previo. Opacidades nodulares de morfología triangular y adosadas en el lóbulo superior derecho (imagen 162) y en región apical izquierda (imagen 115), con el aspecto de linfonodos intrapulmonares. No han aparecido nuevos nódulos pulmonares. Pericardio y superficies pleurales sin alteraciones. Grandes vasos mediastínicos de calibre y trayecto conservados. Corazón de tamaño normal. Calcificaciones en vasos coronarios. No se observan linfonodos mediastínicos ni axilares aumentados de tamaño. Adenopatías paracardíacas derechas de hasta 10 mm, de discreto mayor tamaño (antes de 8 mm). Esqueleto torácico sin lesiones de aspecto infiltrativo evidentes. Cambios degenerativos en columna dorsal. Nódulo tiroideo derecho sin cambios. Reservorio de quimioterapia en región pectoral derecha, con extremo distal del catéter en vena cava superior.

IMPRESIÓN DIAGNÓSTICA:
Dos pequeños nódulos pulmonares de naturaleza indeterminada, estables. Leve aumento de tamaño de las adenopatías paracardíacas derechas Ateromatosis de vasos coronarios. Nódulo tiroideo derecho sin cambios.